Informe de TC de tórax

Descripción de hallazgos:
Árbol traqueo-bronquial principal permeable. Pulmones adecuadamente insuflados, no se observan focos de condensación. Quiste aéreo de 13 mm en lóbulo medio. Nódulos poligonales menores de 6 mm, ápicoposterior derecho y basal anteromedial izquierdo, compatibles con linfonodos. No se observa derrame pleural ni neumotórax. Corazón de tamaño normal. Calcificaciones coronarias. No se observa derrame pericárdico. Grandes vasos mediastínicos de trayecto normal. Aumento de calibre de la aorta ascendente, mide 38 mm de diámetro. Ateromatosis cálcica del arco aórtico, aorta descendente y vasos supraaórticos. El tronco de la arteria pulmonar es de calibre normal, mide 25 mm. Linfonodos prominentes prevasculares e hiliares izquierdos. Masa con densidad de partes blandas centrada en el tercer arco costal posterior izquierdo, que expande y destruye la cortical de la tercera costilla, con compromiso de la articulación costo vertebral, de los cuerpos vertebrales T2 y T3 y parte de los elementos posteriores de T3. Hacia posterior alcanza el músculo romboides mayor ipsilateral, no identificándose un claro plano de clivaje. Mide 45 x 143 x 49 mm en los ejes transverso, anteroposterior y cefalocaudal respectivamente. Vértebras en bloque de T4 a L1, con acuñamiento anterior de T11. Nódulo paravertebral izquierdo que puede corresponder a parte de la lesión o una adenopatía. Esteatosis hepática. Granulomas esplénicos. Nefrolitiasis izquierda.

Impresión:
Lesión lítica expansiva costal izquierda, con componente de partes blandas que compromete las vértebras T2 y T3. Ateromatosis aortocoronaria. Dilatación de la aorta ascendente.